TC de tórax
Hallazgos: Tráquea y bronquios principales permeables. Nódulo sólido del segmento lateral del lóbulo medio (Imagen 126) y el nódulo subpleural del segmento basal posterior del lóbulo inferior derecho (Imagen 166), ambos sin cambios. No se observan focos de condensación ni otros nódulos pulmonares. No se identifica derrame pleural ni pericárdico. Corazón de tamaño normal. Grandes vasos mediastínicos permeables y de calibre conservado. Adenopatía hiliar derecha ha aumentado de tamaño, de 7 a 9 mm en su eje corto. Adenopatias preaortica de 11 mm y paratraqueal derecha de 9 mm , ambas de mayor tamaño. Reservorio de quimioterapia en el espesor del tejido celular subcutáneo pectoral derecho con extremo distal en la vena cava superior. Engrosamiento del plano cutáneo superficial de la mama izquierda, asociado a opacidades densas en el tejido glandular, sin cambios. Aumento tanto del tamaño, como de cantidad de las lesiones oseas, observándose lesiones en todos los cuerpos vertebrales, y los procesos espinosos, esclerosis difusa del cuerpo de L1. Las lesiones del manubrio esternal, clavícula izquierda y 9° arco costal se observan sin cambios. Ha aparecido una lesión en el 2° arco costal anterior derecho. Fractura antigua del 10° arco costal posterior izquierdo.
Impresión diagnóstica: Aumento del tamaño de adenopatías hiliar derecha y mediastinicas. Aumento de los implantes óseos.